TC de tórax

Hallazgos:
Vía aérea principal permeable. Pulmones adecuadamente insuflados. Estabilidad en el tamaño del nódulo sólido en el segmento basal lateral del LII, mide 6 mm. No han aparecido nódulos sospechosos ni condensaciones. Superficies pleurales ni pericárdicas sin alteraciones. Corazón de tamaño normal. Ateromatosis coronaria. Grandes vasos mediastínicos de calibre y trayecto habitual. Ateromatosis aórtica. No han aparecido adenopatías mediastínicas. Esqueleto torácico sin lesiones agresivas ni infiltrativas. Catéter glandular derecho con extremo distal en vena cava superior.

Impresión:
Estabilidad del tamaño del nódulo pulmonar izquierdo, de aspecto indeterminado. Examen sin evidencia de diseminación intratorácica de primario conocido.